TOMOGRAFÍA COMPUTADA DE TÓRAX

DESCRIPCIÓN DE HALLAZGOS:
Árbol tráqueo-bronquial principal permeable. Grandes vasos mediastínicos de trayecto normal. Tronco de arteria pulmonar de calibre normal, mide 24mm. Leve dilatación de aorta ascendente, alcanzando un diámetro de 44 mm, sin cambios significativos respecto a examen previo. Compromiso difuso del parénquima pulmonar, bilateral, actualmente caracterizado por opacidades reticulares de distribución periférica, con bronquiolectasias por traccion, con áreas en vidrio esmerilado , que ha aumentado significativamente respecto a examen previo. No se observa derrame pleural. Linfonodos mediastínicos prominentes, algunos calcificados. Corazón de tamaño normal. No se observa derrame pericárdico. Ateromatosis aortica.

IMPRESIÓN:
Enfermedad intersticial del parénquima pulmonar con elementos de fibrosis, que ha aumentado respecto a examen previo. Considerar la posibilidad de toxicidad por drogas. Leve dilatacion de aorta ascendente. Ateromatosis aortica.